Hallazgos:
Se logra adecuada opacificación de arteria pulmonar y ramas segmentarias. No se observan defectos de llene luminales sugerentes de trombo. Arteria pulmonar de calibre normal (27 mm) a nivel de la bifurcación. Cámaras cardiacas aumentadas de tamaño, sin desviación septal y con relación VD/VI menor a 1. Grandes vasos mediastínicos de calibre normal. Placas de ateroma calcificadas aórticas. Pulmones hipoinsuflados. Árbol tráqueo-bronquial principal permeable, con secreciones en bronquios derechos. Se identifica dilatación y engrosamiento irregular de bronquios de segmentos posteriores bilaterales, tanto superiores como inferiores, asociado a disminución de volumen y condensaciones atelectásicas de dichos segmentos, más evidente a derecha. No se observa derrame pleural ni neumotórax. No se observa linfonodos mediastínicos aumentados de tamaño. Hernia hiatal por deslizamiento de pequeño tamaño. Acuñamiento de cuerpo vertebral dorsal bajo.

Impresión diagnóstica:
Examen sin evidencias de tromboembolismo pulmonar. Condensaciones atelectásicas de segmentos posteriores bilaterales, de probable origen infeccioso. Cardiomegalia. Pequeña hernia hiatal Ateromatosis calcica de la aorta torácica. Deformidad en cuña de vértebra dorsal baja, de aspecto degenerativo